Descripción de hallazgos:
Árbol tráqueo-bronquial principal permeable. Grandes vasos mediastínicos de trayecto y calibre normal. Pulmones bien insuflados. En el segmento basal lateral del lóbulo inferior derecho, se identifica un pequeño foco de condensación. No se observa neumotórax. No se observa linfonodos mediastínicos aumentados de tamaño. Corazón de tamaño normal. Fractura de rasgo oblicuo de ambos tercios medios de las 1° costillas, desplazada a derecha, con una distracción de los fragmentos de 4 mm, y no desplazada a izquierda. Fractura conminuta del arco posterior de la 8° y 9° costillas derechas. Fractura de rasgo oblicuo del tercio medio de la clavícula derecha, con desplazamiento hacia lateral del segmento distal, con una distracción de 4 mm. Mínimo derrame pleural derecho.

Impresión:
Fractura clavícula derecha, no desplazada. Fractura de ambas 1° costillas, desplazada a derecha. Fractura conminuta de la 8° y 9° costillas derechas. Foco de contusión pulmonar basal derecho. Mínimo derrame pleural derecho.